Tomografía computada de tórax
Hallazgos: Vía aérea principal permeable. Algunas secreciones en el bronquio fuente izquierdo. Leve engrosamiento de las paredes bronquiales y escasas bronquiectasias cilíndricas en el segmento anterior del lóbulo superior derecho. Focos de relleno alveolar y opacidades en vidrio esmerilado de distribución en parche que comprometen principalmente el lóbulo superior derecho y, en menor medida, el segmento ápico posterior del lóbulo superior izquierdo y los segmentos basales del lóbulo inferior derecho. Opacidad nodular de bordes espiculados asociada a leve retracción de los bronquios adyacentes ubicada en el segmento posterior del lóbulo superior derecho, de 10 mm. Fenómenos atelectásicos en el los lóbulos inferiores. Leve derrame pleural bilateral. Pequeño foco de engrosamiento pleural parcialmente calcificado en la superficie diafragmática de la pleura a derecha y calcificaciones puntiformes en la periferia de la región basal izquierda. Marcapasos en pared torácica anterior izquierda con electrodos con extremos en aurícula y ventrículo derechos. Aumento de calibre de la aorta ascendente hasta 43 mm. y del tronco de la arteria pulmonar hasta 37 mm. Calcificaciones parietales aórticas en arterias coronarias. Corazón de tamaño aumentado a expensa de las aurículas. Linfonodos mediastínicos menores de 10 mm., algunos calcificados. Pequeña hernia hiatal por deslizamiento. Calcificaciones esplénicas.
Impresión diagnóstica: Compromiso alveolar multifocal de predominio en el lóbulo superior derecho, posiblemente de naturaleza inflamatoria- infecciosa. Nódulo pulmonar derecho sospechoso. Leve derrame pleural bilateral. Ateromatosis cálcica aorto coronaria. Dilatación de aorta ascendente. Aumento de calibre del tronco de la arteria pulmonar, que puede traducir hipertensión pulmonar. Cardiomegalia.